TC de tórax
Hallazgos: Tenue defecto de llenado parcial sospechoso de trombo en tronco anterior del lóbulo superior derecho. No se observa otros defectos de llenado. El calibre de la arteria pulmonar es normal (21 mm de diámetro). Relación ventrículo derecho-izquierdo es menor a 1. Corazón de tamaño normal. No se observa derrame pericárdico. Aorta de calibre normal. No se observa linfonodos mediastínicos mayores de 10 mm. Parénquima pulmonar bilateral sin evidencias de condensación.
Impresión: Imagen sospechosa de trombo en tronco anterior del lobulo superior derecho.